TC de tórax

Hallazgos:
Artefacto por movimiento respiratorio, que degrada la calidad del estudio. Vía aérea principal permeable. Tubo traqueal a 50 mm de la carina. Atelectasia completa del lóbulo inferior derecho y atelectasia parcial de lóbulo medio y lóbulo inferior izquierdo. No se identifica nódulos sospechosos. Leve derrame pleural izquierdo y moderado a derecha. Grandes vasos mediastínicos permeables y de calibre conservado. Placas de ateroma calcificadas parietales aórticas y en troncos supraaórticos. Corazón con aumento de tamaño de las aurículas. Calcificaciones coronarias. No se observa derrame pericárdico. Linfonodos mediastínicos de tamaño normal. Sonda enteral avanzada a abdomen. Tiroides aumentada de tamaño en forma difusa, con pequeños nódulos hipodensos y calcificaciones. Catéter yugular derecho con extremo distal en vena cava superior. Acuñamiento del cuerpo vertebral T9. Mínimo enfisema de partes blandas de la unión toracoabdominal derecha.

Impresión diagnóstica:
Atelectasia lobar inferior derecha y atelectasias parciales de lóbulo medio y lóbulo inferior izquierdo. Derrame pleural bilateral. Ateromatosis aortocoronaria. Cardiomegalia leve. Bocio. Acuñamiento vertebral dorsal inferior.